Tomografía computada de tórax

Hallazgos:
Árbol traqueo-bronquial principal permeable. Secreciones a nivel de la tráquea. Nódulo hipodenso alargado de 8 mm con aspecto de tapón mucoso en el bronquio segmentario apico-posterior del lóbulo superior izquierdo, asociado a dilatación bronquial focal. Bronquiectasias cilíndricas en el lóbulo medio. Sin imágenes de condensación. No se observa nódulos sospechosos. Se aprecian pequeños nódulos completamente calcificados en ambos campos pulmonares, benignos. Placas pleurales calcificadas en las regiones basales posteriores. Gran hernia hiatal con ascenso gástrico al tórax, las regiones cardial y pilórica conservan su posición pero la curvatura mayor se encuentra hacia superior. Dicha hernia determina atelectasias pasiva parciales de los lóbulos inferiores. Corazón de tamaño normal. Leve derrame pericárdico. Grandes vasos mediastínicos de trayecto y calibre normales. Tortuosidad de ambas arterias carótidas comunes No se observa linfonodos mediastínicos aumentados de tamaño. Linfonodo calcificado hiliar izquierdo. Esqueleto torácico sin lesiones traumáticas ni infiltrativas evidentes. Pequeños nódulos hipodensos tiroideos.

Impresión:
Gran hernia hiatal con ascenso gástrico al tórax y signos de vólvulo organoaxial. Leve derrame pericárdico. Pequeñas bronquiectasias en lóbulos superiores.